Tomografía computada de tórax

Descripción de hallazgos:
Vía aérea principal permeable. Nódulos sólidos bilaterales, el de mayor tamaño ubicado en el segmento basal posterior del lóbulo inferior izquierdo de 28 x 25 mm, que contacta la pleura parietal, y otro adyacente a la cisura mayor derecha de 10 mm. Pequeño Nódulo calcificado de 2 mm en el segmento basal posterior del lóbulo inferior derecho (imagen 245). No se observan focos de condensación. Tampoco se identifica derrame pleural ni pericárdico. Corazón de tamaño normal. Grandes vasos mediastínicos de trayecto y calibre normal. No se observa linfonodos mediastínicos, hiliares ni axilares aumentado de tamaño. Lesión lítica de bordes geográficos y parcialmente escleróticos en el manubrio esternal de 12 mm, sin compromiso cortical, de aspecto no agresivo.

Impresión:
Nódulos pulmonares bilaterales de aspecto metastásico.